Tomografía computada de tórax
Hallazgos: Cateter venoso subclavio izquierdo con extremo distal anterior al callado aortico. Cambios postquirúrgicos de mastectomía derecha. Árbol tráqueo-bronquial principal permeable. Pequeño traqueocele posterior derecho. Grandes vasos mediastínicos de trayecto y calibre normal. Pulmon derecho disminuido de volumen a expensas de atelectasia de todo el lóbulo superior derecho. Además, en el mismo pulmon se observa engrosamiento intersticial peribroncovascular y algunas áreas de engrosamiento septal, con características de linfangitis carcinomatosa. Calcificaciones pleurales a derecha, probablemente en contexto de pleurodesis. Mínimo derrame pleural ipsilateral. Nódulos pulmonares bilaterales de mayor cuantía a izquierda, el mayor de ellos en segmento superior de la língula de 8. A derecha, en segmento superior del lóbulo inferior de 3 mm Adenopatia en ventana aortopulmonar de 10 mm de diámetro menor, en cadena mamaria interna derecha de 9 mm de diámetro menor. Ateromatosis cálcica de callado aortico, carótida común y aorta descendente. Corazón de tamaño normal. El examen en ventana ósea muestra cambios degenerativos multisegmentarios, sin evidencia de lesiones de sustitución líticas ni blásticas.
Impresión diagnóstica: Atelectasia completa del LSD asociado a linfangitis carcinomatosa ipsilateral. Plantea el diagnostico diferencial entre diseminación de primario conocido y primario pulmonar. Nódulos pulmonares bilaterales de mayor cuantía a izquierda, de aspecto indeterminado.